Hallazgos:
Artefacto por movimiento respiratorio. Árbol traqueo-bronquial principal permeable. Secreciones en tráquea. Persisten los focos de condensación de densidad heterogénea e imágenes de relleno alveolar en lóbulos inferiores, mayor a izquierda. Ha aparecido atelectasia parcial del LII. El foco basal derecho ha disminuido de tamaño. Tenue vidrio esmerilado bilateral parcheado. Derrame pleural moderado a izquierda y de leve cuantía a derecha. Pericardio sin alteraciones. Signos de repermeabilización parcial de rama lobar de la arterial pulmonar para el lóbulo inferior izquierdo, persistiendo algunos defectos de llene para ramas segmentarias. Corazón de tamaño normal con relación VD/VI menor a 1. Calcificaciones de arterias coronarias. Restantes vasos mediastínicos de trayecto y calibre normales. Tronco de la arteria pulmonar de calibre conservado, mide 25 mm. Defecto de llene central hipodenso en la vena yugular interna derecha compatible con trombo. No se observa linfonodos mediastínicos mayores a 10 mm. Esqueleto torácico sin lesiones traumáticas ni infiltrativas evidentes. Nódulos tiroideos bilaterales, con un nódulo mixto dominante a derecha de aproximadamente 38 mm.

Impresión diagnóstica:
Focos de condensación bibasales. Moderado derrame pleural izquierdo y leve a derecha. Tromboembolismo pulmonar parcialmente recanalizado del LII, sin signos de sobrecarga ventricular derecha. Trombo de aspecto reciente yugular interno derecho.